TC de tórax
Hallazgos: Vía aérea central principal permeable. No se identifican focos de condensación ni nódulos pulmonares sospechosos mayores de 3 mm. Nódulo poligonal subpleural basal posterior izquierdo de 4 mm (imagen 198 ) y otros adosados, p.ej. en la cisura menor derecha de 7 mm y a la cisura izquierda de 5 y 7 mm, con aspecto de linfonodos intrapulmonares. Pequeños granulomas calcificados bilaterales menores de 3 mm (imágenes 76 y 105). Corazón de tamaño normal. Superficies pleurales y pericardio sin alteraciones. Grandes vasos mediastínicos de calibre y trayecto conservados. Como variante anatómica la arteria vertebral izquierda nace del arco aórtico. Esqueleto torácico sin lesiones agresivas evidentes. Cambios degenerativos en columna dorsal. Lesión con densidad adiposa homogénea y de morfología fusiforme, en relación con el tendón de la cabeza corta del bíceps braquial izquierdo y cercano a su inserción con la apófisis coracoides, que desplaza hacia anterior la arteria y vena subclavias izquierdas.. Esta lesión mide aproximadamente 58 x 36 x 55 mm en sus diámetros principales. Nódulos tiroideos bilaterales, el mayor en lóbulo derecho de 10 mm y con calcificaciones.
Impresión: Estudio pulmonar sin hallazgos patológicos significativos. Nódulos tiroideos bilaterales. Lesión de estirpe lipomatosa, que impresiona en relación a la cabeza corta del músculo bíceps braquial.